TC DE TÓRAX
HALLAZGOS: Arbol tráqueo bronquial principal permeable, se observa una pequeña imagen nodular en la pared posterior del bronquio principal derecho, sugerente de mucosidad. No se observan imágenes de condensación. Nódulo pulmonar sólido de 5 mm. en el segmento basal lateral izquierdo. Discretas imágenes reticulares basales posteriores bilaterales, que pueden estar en contexto de decúbito. Bronquiectasias cilíndricas bibasales aisladas. Quiste enfisematoso izquierdo de 11 mm en el LSI. Finas bandas atelectásicas basales. Linfonodos mediastínicos menores de 10 mm. Linfonodo axilar izquierdo de 10 mm., inespecífico. La aorta ascendente mide 37 mm. y el tronco de la arteria pulmonar mide 31 mm. Placas de ateroma calcificadas del arco aórtico, tronco supraaórticos, aorta descendente y arterias coronarias. Leve dilatación de la vía biliar, mide 12 mm. a nivel del hilio, con afinamiento hacia distal. No se observa un factor obstructivo evidente en este examen. En el segmento medio del riñón izquierdo se observa una lesión nodular espontáneamente densa de 6 mm. Esqueleto óseo torácico sin alteraciones.
IMPRESIÓN DIAGNÓSTICA: Bronquiectasias bibasales aisladas. Pequeño nódulo pulmonar basal izquierdo, de naturaleza indeterminada. Leve dilatación del tronco de la arteria pulmonar. Ateromatosis cálcica aórtica, de troncos supraaórticos y de arterias coronarias.